Informe de TC de tórax

Hallazgos:
Árbol tráqueobronquial principal permeable. No se observan focos de condensación. Nódulo sólido pulmonar en el segmento superior del lóbulo inferior derecho, de bordes lobulados, relativamente bien definidos, asociado a densidades lineales adyacentes sugerentes de material de sutura. . Presenta algunas calcificaciones excéntricas. Mide 28mm de diámetro mayor (previo 24mm). En el segmento anterior del lóbulo superior izquierdo se identifican dos nódulos de 5 y 4mm de naturaleza inespecífica, sin cambios con respecto a examen anterior. Banda atelectásica en la base derecha. Discreto enfisema centrolobulillar. Grandes vasos mediastínicos de trayecto y calibre normales. Cavidades cardíacas de tamaño normal. Ateromatosis calcificada de aorta, coronarias y troncos supraaórticos. No se identifican linfonodos aumentados de tamaño. Catéter venoso central en vena cava superior. No se observa derrame pericárdico.

Impresión diagnóstica:
Nódulo pulmonar de aspecto neoplásico en el segmento superior del lóbulo inferior derecho que ha aumentado de tamaño en forma significativa en relación a examen de Junio del 2013. Dos nódulos pulmonares en el lóbulo superior izquierdo de naturaleza indeterminada, estables en tamaño. Ateromatosis aortocoronaria y de tronco supraaórtico.